Tomografía computada de tórax
Descripción de hallazgos: Tráquea y bronquios principales de configuración normal. No se identifican imágenes de condensación ni masas pulmonares. Nódulo de 3 mm en el segmento anteromedial del lóbulo inferior izquierdo. Al comparar con previo este nódulo era tenuemente visible y parece no presentar variaciones. No hay signos de derrame pleural ni neumotórax. Aorta torácica, arteria pulmonar y troncos supraaórticos permeables, de calibres normales. Ateromatosis aortica Corazón de tamaño normal, sin derrame pericárdico. No se identifican linfoadenopatías mediastínicas ni hiliares. Linfonodos mediastínicos calcificados
Impresión diagnóstica: Pequeño nódulo pulmonar izquierdo de naturaleza indeterminada.